TC de tórax
Hallazgos: Examen técnicamente adecuado, con buena opacificación de tronco arterial pulmonar y sus ramas. No se identifica defectos de llenado sugerentes de trombos. Dilatación del VI. Relación VD/VI menor a 1. No se observa derrame pericárdico. Tronco de la arteria pulmonar de calibre normal, mide 27 mm. Resto de los grandes vasos mediastínicos de trayecto calibre normales. Superficies pleurales sin alteraciones. Se observa adenopatías mediastínicas. Vía aérea central permeable. Ha aparecido extenso vidrio esmerilado que compromete ambos pulmonares, áreas de mayor densidad parcheada de predominio peribroncovascular y porciones declives, asociado a discreto engrosamiento septal apical y bibasal. Leve enfisema paraseptal. No se observan lesiones óseas destructivas.
Impresión: Sin evidencia de tromboembolismo pulmonar. Signos de edema pulmonar. Dilatación del VI. Leve enfisema paraseptal.